TC de tórax
Hallazgos: Examen técnicamente limitado por artefactos por movimiento. En estas condiciones: Árbol traqueo-bronquial principal permeable. Opacidades parcheadas en vidrio esmerilado, de predominio periféricas y bilaterales, asociadas a áreas de engrosamiento septal (con patrón de "crazy paving”) subpleurales en ambos lóbulos superiores y lóbulo medio. Focos de condensación subpleurales con algunos signos de organización en ambos lóbulos inferiores. Finas bandas atelectásicas bibasales. Superficies pleurales y pericardio sin alteraciones. Corazón de tamaño normal. Grandes vasos mediastínicos de trayecto y calibre normales. Pequeñas adenopatías hiliares bilaterales calcificadas. Pequeño foco de enostosis en el segundo arco costal derecho. No se puede caracterizar adecuadamente la estructura ósea por artefactos. Pequeña hernia hiatal por deslizamiento
Impresión: Presencia de áreas en vidrio esmerilado, periféricas y bilaterales asociadas a áreas de engrosamiento septal y focos de condensación bibasales con signos de organización. Hallazgos altamente sospechosos de neumonía COVID 19.